Hallazgos:
Tráquea y bronquios principales permeables. Secreciones traqueales, con ocupación del bronquio para lóbulo inferior derecho. Foco de condensación que compromete los segmento superior y basal posterior del lóbulo inferior derecho, con realce heterogéneo del parénquima y centro hipodenso no realzante (35 x 39 mm), asociando la presencia de burbujas de gas en su interior. No se observa nódulos sospechosos. Imagen quística aérea de 6 mm aislada en el lóbulo inferior izquierdo, inespecífica. Leve derrame pleural derecho y laminar izquierdo. Pericardio sin alteraciones. Corazón de tamaño normal. Calcificaciones en arterias coronarias. Grandes vasos mediastínicos de calibre normal. Placas de ateroma parcialmente calcificadas en arco y porción descendente de la aorta y en vasos supraaórticos. Adenopatías subcarinales e hiliares derechas de hasta 12 mm. Esqueleto torácico sin lesiones infiltrativas evidentes.

Impresión:
Foco de condensación abscedado en lóbulo inferior derecho. Adenopatías mediastínicas e hiliares derechas. Leve derrame pleural derecho y laminar izquierdo. Ateromatosis aortocoronaria y de vasos supraaórticos.